Informe de TC de tórax

Hallazgos:
La arteria pulmonar y sus ramas presentan adecuada opacificación tras la administración de medio de contraste. No se identifica defectos de llenado sugerentes de trombos en arterias pulmonares. Defecto de llenado a nivel de tercio proximal de vena subclavia izquierda y en relación a fractura de tercio proximal de clavícula, determinando importante desarrollo de circulación colateral. Estenosis de carácter moderado a severo de origen ateroesclerótico en el origen de la arteria subclavia izquierda, con repermeabilización a distal. El tronco de la arteria pulmonar mide 20 mm de diámetro. Aorta permeable con múltiples placas de ateroma calcificadas en su pared. Corazón aumentado de tamaño, principalmente a expensas de cavidades derechas. No hay derrame pericardio. Traquea y bronquios principales permeables. No se observa focos de condensación sugerentes de neumonia en ambos campos pulmonares así como tampoco evidencias de congestión pulmonar. Derrame pleural bilateral de leve cuantía algo mayor a izquierda asociado a atelectasias bibasales.

Impresión diagnóstica:
Examen negativo para TEP. Trombosis del tercio proximal de la vena subclavia izquierda de aspecto crónico. Estenosis de carácter moderado a severo del origen de la arteria subclavia izquierda. Derrame pleural bilateral de carácter leve.